Hallazgos: Raíz aórtica y aorta torácica de calibre normal en todos sus segmentos, sin imágenes de hematomas intramurales ni flaps de disección. Su calibre máximo es de 23 mm en aorta ascendente y a nivel de la unión toracoabdominal es de 15 mm. Troncos vasculares supraaórticos de origen convencional, permeables, sin alteraciones parietales significativas. Normal origen de los vasos coronarios. Corazón de tamaño normal. Pericardio fino, sin derrame. Superficies pleurales sin alteraciones. Tronco de la arteria pulmonar de calibre normal, sin defectos de llene sugerentes de trombos en sus ramas principales evaluables. Árbol traqueobronquial principal permeable. No se aprecian focos de condensación ni nódulos pulmonares sospechosos. Linfonodos mediastínicos de tamaño normal. Tejido tímico en mediastino anterior. Esqueleto torácico sin lesiones agresivas evidentes.
Impresión: Estudio sin hallazgos patológicos significativos.